Hallazgos: Tráquea y bronquios fuentes permeables. Grandes vasos mediastínicos de calibre y trayecto conservado. En parénquima pulmonar existe enfisema centrolobulillar y paraseptal. Además se observa alguna bandas atelectásicas asociadas a bronquiectasias y bronquioloectasias de predominio en lóbulos superiores que alternan con algunas áreas de enfisema. El nódulo subpleural del segmento lateral del lóbulo medio sin cambios al comparar con estudio anterior. Resto de nódulos pulmonares derechos no presentan cambios. No han aparecido nuevos nódulos. No se observa derrame pleural ni neumotórax Adenopatía subcarinal de 11 aproximadamente. Resto de linfonodos mediastínicos de tamaño conservado. Corazón de tamaño normal. Calcificaciones parietales de aorta torácica en arco aórtico y segmento descendente. En ventana ósea destaca sifosis dorsal.
Impresión diagnóstica: Nódulos pulmonares sin cambios. Cambios cicatriciales pulmonares, de predominio en lóbulos superiores. Bronquiectasias bilaterales y enfisema pulmonar.